Hallazgos:
El examen no muestra focos de sangrado activo en el tórax. No se observan defectos de llene en el árbol arterial pulmonar central. Los artefactos de movimiento impiden evaluar en forma adecuada ramas segmentarias y subsegmentarias. Grandes vasos mediastínicos permeables, de trayecto conservado. El tronco de la arteria pulmonar mide 27 mm. Corazón de tamaño normal. No se identifica derrame pericárdico. Adenopatías cervicales inferiores izquierdas de hasta 13 mm. No se observan linfonodos mediastínicos, hiliares ni axilares mayores de 10 mm. Vía aérea principal permeable. Leve aumento de tamaño de algunas de las opacidades nodulares , en particular el nódulo excavado de la língula que mide 30 mm (anterior de 25 mm, imagen 159), con aumento de la excavación. Ha disminuido el leve derrame pleural bilateral, actualmente de predominio izquierdo, sin signos de loculación. Atelectasia parcial de los lóbulos inferiores y bandas atelectásicas bibasales. No se observan lesiones óseas de aspecto agresivo. Fracturas antiguas costales superiores izquierdas e inferiores derechas. Tiroides levemente aumentada tamaño. Catéteres yugular y epicutáneo izquierdos, ambos con sus extremos distales en vena cava superior.

Impresión:
Examen sin signos de sangrado activo a nivel torácico. Leve aumento de tamaño de las lesiones nodulares pulmonares. El compromiso nodular excavado es compatible con compromiso pulmonar por linfoma. El dg diferencial incluye focos infecciosos.